Informe de TC de tórax
Descripción de hallazgos: Aorta torácica permeable y de calibre normal, no se observa flap de disección ni hematoma intramural. Troncos supraaórticos, tronco celíaco, arteria mesentérica superior y arterias renales permeables en sus orígenes. Corazón de tamaño normal, no se observa derrame pericárdico. Dilatación de arterias bronquiales bilaterales hasta 3,6 mm, nacen desde la aorta descendente proximal y se dirigen a ambos hilios, pero principalmente al izquierdo. Tronco arterial pulmonar de calibre normal, sin trombos en sus ramas principales. No se observa derrame pleural. Tampoco adenopatías. Linfonodos calcificados hiliares izquierdos. Vía aérea principal permeable. Bronquiectasias varicosas y cilíndricas en el segmento apicoposterior del lóbulo superior izquierdo, con algunos nódulos calcificados en el mismo lóbulo. No se observa focos de condensación ni nódulos de carácter sospechoso. Trazas de enfisema centroacinar. Sin lesiones óseas de carácter agresivo.
Impresión: Bronquiectasias del lóbulo superior izquierdo. Dilatación de arterias bronquiales.